INFORME DE TC DE TÓRAX
DESCRIPCIÓN DE HALLAZGOS: Árbol traqueo bronquial principal permeable. En el segmento posterior del lóbulo superior derecho, se identifica una masa de contornos espiculados, captante de contraste que amputa los bronquios segmentarios y que contacta la pleura parietal de la pared torácica y de la cisura mayor, determinando retracción y fenómenos atelectásicos. Mide aproximadamente 51 x 46 x 44 mm, de eje transverso, antero posterior y longitudinal respectivamente. No se observan nódulos periféricos. Pequeño nódulo poligonal adyacente a la cisura menor de 8 mm. Enfisema pulmonar leve. El resto de las superficies pleurales y pericardio no muestran alteraciones. No se observa derrame. Corazón de tamaño normal. Grandes vasos mediastínicos de calibre y trayecto conservado. Tenue ateromatosis aórtica y de troncos supra aórticos. Adenopatía hiliar derecha de 16 mm. Linfonodos paratraqueales inferiores y subcarinales menores a 10 mm., con hilio conservado. No se observan adenopatías supraclaviculares ni axilares. No se observan lesiones óseas destructivas en esqueleto torácico. Nódulos tiroideos derechos, de hasta 12 mm. Quistes hepáticos.
IMPRESIÓN: Masa pulmonar en lóbulo superior derecho, de aspecto neoplásico. Adenopatía hiliar izquierda. Enfisema pulmonar leve. Ateromatosis aórtica. Nódulos tiroideos derechos, que se sugiere estudiar dirigidamente con ultrasonido.